TOMOGRAFÍA COMPUTADA DE TÓRAX

HALLAZGOS:
Árbol tráqueo-bronquial principal permeable. Grandes vasos mediastínicos de trayecto y calibre normal. Corazón de tamaño normal. Pulmones bien insuflados, sin imágenes de condensación ni nódulos. Se observa enfisema paraseptal y centroacinar bilateral leve de predominio en lóbulos inferiores, con bula de mayor tamaño de 27 mm en línea mediastínica posterior, sin cambios con respecto a examen previo. No se observa derrame pleural. No se observa linfonodos mediastínicos aumentados de tamaño.

IMPRESIÓN DIAGNÓSTICA:
Enfisema pulmonar.